TC DE TÓRAX

Antecedente: CA de colon. Control. Hallazgos Tráquea y bronquios permeables, de calibre normal. Parénquima pulmonar de estructura normal, sin focos de condensación ni nódulos sospechosos. No se observa derrame pleural. Grandes vasos del mediastino de trayecto y calibre conservado. Corazón de tamaño normal. No se observan adenopatías hiliares o mediastínicas. No se identifican lesiones óseas.

IMPRESIÓN DIAGNÓSTICA:
Examen sin hallazgos sugerentes de diseminación de su enfermedad en el tórax.